Informe de TC de tórax

Hallazgos:
Tráquea, bronquios principales permeables. Pulmones adecuadamente insuflados. En el lóbulo superior izquierdo hay un nódulo sólido polilobulado, que mide 12 por 9 mm (imagen 65). Nódulo de 4 mm en lóbulo inferior derecho (imagen 77). Tractos fibrosos residuales en ambos vértices pulmonares. Superficies pleurales normales, sin derrame pleural. No hay derrame pleural ni derrame pericárdico. Corazón y estructuras vasculares y mediastino de calibre y trayecto normal. En cuadrante externo de la mama derecha se observa una masa infiltrativa , en la axila derecha Hay múltiples adenopatías. No se demostró lesiones óseas destructivas.

Impresión:
Nódulo pulmonar de lóbulo superior izquierdo con aspecto sospechoso de una lesión neoplásica, en el contexto probablemente secundaria, nódulo indeterminado del lóbulo inferior derecho. Masa de la mama derecha asociada a adenopatías axilares derechas.